TC de tórax

Hallazgos:
Aorta torácica prominente, mide hasta 44 mm en su porción descendente, presenta trayecto conservado en todos sus segmentos. Se asocia a múltiples placas ateromatosas aortocoronarias y de troncos supraaórticos. No identifican hematomas, sitios de sangrado activo ni flaps d disección. Tronco de la arteria pulmonar de 32mm de diámetro. Corazón de tamaño normal. Linfonodos mediastínicos de tamaño normal. Superficies pleurales y pericardio sin alteraciones. Árbol traqueo-bronquial principal permeable. Atelectasias subsegmentarias del lóbulo medio y basal posterior, no se identifican imágenes de condensación ni nódulos. Esqueleto torácico sin lesiones. Ascenso del hemidiafragma derecho con profusión de contenido intestinal.

Impresión:
Ateromatosis aortocoronaria. Dilatación de la aorta descendente.